Hallazgos: Tráquea y bronquios principales permeables. Pulmones bien expandidos, sin imágenes de condensación. Pequeña opacidad subpleural en el segmento posterior del lóbulo superior derecho, de 4 mm, de aspecto benigno. No se demuestra nódulos sospechosos. No hay adenopatías mediastínicas hiliares ni supraclaviculares. Corazón y vasos de calibre y trayecto normales.
Impresión: Sin evidencias de diseminación torácica. Pequeña opacidad subpleural de aspecto benigno en el lóbulo superior derecho.